TC de tórax

Hallazgos:
Examen técnicamente adecuado, con buena opacificación de la arteria pulmonar y sus ramas. No se observa defectos de llene en el árbol arterial pulmonar compatibles con trombos. Tronco de la arteria pulmonar de 20 mm de diámetro. Cámaras cardiacas de tamaño conservado, con relación VD/VI < 1. No se observa derrame pericárdico. Grandes vasos mediastínicos de trayecto y calibre normales. No se observa linfonodos mediastínicos aumentados de tamaño. Árbol traqueo-bronquial principal permeable. Tubo traqueal de 21 mm de la carina. Moderado derrame pleural bilateral. Atelectasia parcial de los lóbulos inferiores. No se observa focos de condensación. Esqueleto torácico sin lesiones traumáticas ni infiltrativas evidentes. Catéter venoso yugular derecho con extremo distal en vena cava superior. Sonda enteral con extremo distal en estómago.

Impresión diagnóstica:
Examen sin evidencias de tromboembolismo pulmonar. Moderado derrame pleural bilateral. Atelectasia parcial de los lóbulos inferiores.